INFORME DE TC DE TÓRAX

DESCRIPCIÓN DE HALLAZGOS:
Árbol traqueo-bronquial principal permeable. Leve enfisema centrolobulillar y paraseptal en los lóbulos superiores. Tres nódulos pulmonares sólidos de hasta 2 mm en el segmento posterior del LSD y en el segmento basal anteromedial del LII, estos últimos calcificados. Banda atelectásica lingular. Superficies pleurales y pericardio sin alteraciones. Corazón de tamaño normal. Calcificaciones en las arterias coronarias. Grandes vasos mediastínicos de trayecto y calibre normales. Escasa ateromatosis calcificada en el arco aórtico. Pequeños linfonodos paraesofágico derecho y en el ligamento gastroehepático. Esqueleto torácico sin lesiones traumáticas ni infiltrativas evidentes.

IMPRESIÓN:
Pequeño nódulo pulmonar en el LSD inespecífico. Ateromatosis aortocoronaria.